Descripción de hallazgos:
Adecuado contraste de arteria pulmonar y ramas segmentarias. No se observan defectos de llene sugerentes de trombos. Arteria pulmonar a nivel de la bifurcación de calibre normal. Cámaras cardiacas de tamaño normal, sin desviación de septo y con relación VD/VI menor a 1. Aorta torácica de calibre normal. No se observa linfonodos mediastínicos aumentados de tamaño. Tráquea y bronquios fuentes permeables, con obstrucción de los bronquios segmentarios de los lóbulos inferiores, especialmente a derecha. Extensas condensaciones de baja densidad, que comprometen casi la totalidad de los lóbulos inferiores y parte del segmento medial del lóbulo medio. Además, se observa algunas opacidades nodulares de relleno alveolar en el lóbulo superior izquierdo. No se observa derrame pleural ni neumotórax.

Impresión:
Examen sin evidencias de tromboembolismo pulmonar. Hallazgos compatibles con neumonia multifocal.